TC de tórax
Descripción de hallazgos: Vía aérea principal permeable. Engrosamiento de paredes bronquiales y fenómenos de impactación mucosa bilaterales. No se observa imágenes de condensación. Extenso enfisema paraseptal y centrolobulillar con presencia de bulas periféricas bilaterales en los lóbulos superiores e inferiores de hasta 7,3 cm. Opacidades nodulares pulmonares bilaterales agrupadas, con patrón en árbol en brote, sugerentes de impactación mucosa bronquial, opacidad plana de 12 mm en el segmento superior del lóbulo inferior derecho. No se observa derrame pleural ni neumotórax. Grandes vasos mediastínicos de trayecto y calibre conservados, con placas de ateroma parietales aórticas. Corazón de tamaño normal. Calcificaciones en arterias coronarias. Linfonodos mediastínicos de hasta 10 mm a nivel subcarinal.
Impresión: Enfisema pulmonar severo asociado a signos de enfermedad de la vía aérea. Ateromatosis cálcica aórtica y de arterias coronarias.